INFORME DE TC DE TÓRAX

HALLAZGOS:
Árbol traqueo-bronquial principal permeable. No se observan focos de condensación. Atelectasias subsegmentarias en lóbulo medio, língula y en segmento basal posterior izquierdo, las dos primeras de aspecto cicatricial. Nódulo sólido de 7 mm en el segmento posterior del lóbulo inferior derecho (imagen 197) asociado a banda fibrosa, de aspecto cicatricial. Algunos nódulos calcificados parenquimatosos bilaterales de hasta 4 mm. No se observan nódulos de aspecto sospechoso. No se observa engrosamiento ni derrame pleural. Tampoco hay evidencias de neumotórax. Corazón de tamaño normal. Mínimo derrame pericárdico. Grandes vasos mediastínicos de trayecto y calibre normales. Ateromatosis calcificada aórtica y de vasos supraaórticos. No se observan linfonodos hiliares ni mediastínicos aumentados de tamaño. Moderados cambios degenerativos de la columna dorso lumbar, asociado a presencia de osificación de ligamento longitudinal anterior. Leve edema del tejido celular subcutáneo del tórax.

IMPRESIÓN:
Nódulo sólido en lóbulo inferior derecho, de aspecto cicatricial. Atelectasia subsegmentarias en lóbulo medio y língula de aspecto cicatricial, y del segmento basal posterior izquierdo. Mínimo derrame pericárdico. Ateromatosis calcificada aórtica y de vasos supraaórticos. Cambios degenerativos de la columna dorsolumbar e hiperostosis esquelética idiopática difusa.